Hallazgos:
Tráquea y bronquios principales permeables. No se observan focos de condensación pulmonar o nódulos pulmonares sospechosos. Pleura y pericardio sin alteraciones. Corazón de tamaño normal. Grandes vasos mediastínicos de trayecto calibre normales. Adenopatías prevasculares, hiliares bilaterales, paratraqueales, para aórticas miden hasta 13 mm. Adenopatías en la cadena mamaria derecha, cervicales inferiores y axilares. Adenopatía retrocrurales de hasta 8 mm No hay evidencia de lesiones óseas traumáticas ni de aspecto agresivo. Pequeño nódulo cutáneo izquierdo de 6 mm.

Impresión:
Adenopatías mediastínicas, hiliares, cervicales inferiores y axilares que pueden estar en contexto de síndrome linfoproliferativo.